TC DE TÓRAX

ANTECEDENTES:
Baja de peso en estudio. Antecedentes familiares de cáncer gástrico.

DESCRIPCIÓN DE HALLAZGOS:
Tráquea y bronquios permeables. En la base del hemitórax derecho se observa engrosamiento septal, aumento atenuación en vidrio esmerilado y opacidades lineales irregulares. No se observan focos de condensación o nódulos sospechosos. Superficies pleurales normales, sin engrosamiento ni derrame. Aorta torácica y arteria pulmonar de calibre conservado. Placas de ateroma en la pared aórtica y arterias coronarias. Corazón,. No se observan adenopatías que litros. Linfonodos cervicales inferiores y tres. Estructura ósea sin lesiones destructivas o infiltrativas.

IMPRESIÓN:
Aumento atenuación en vidrio esmerilado y leve engrosamiento intersticial en la base hemitórax derecho, inespecífico. Podría corresponder a un compromiso inflamatorio-infeccioso.